DESCRIPCIÓN DE HALLAZGOS:
Examen con adecuada opacificación de la arteria pulmonar y sus ramas segmentarias. Pequeños defectos de llene filiformes no oclusivos en la rama derecha de la arteria pulmonar y otro nodular periférico en la rama interlobar izquierda. Arteria pulmonar a nivel de la bifurcación de calibre normal, mide 28 mm. Cámaras cardíacas de tamaño normal, con relación VD-VI < 1. No se observan signos de sobrecarga ventricular. Grandes vasos mediastínicos de trayecto y calibre normales. Aorta con placas calcificadas parietales. Árbol tráqueo bronquial principal permeable. Opacidades reticulares bibasales y periféricas con compromiso predominante del lóbulo inferior derecho. Nódulo calcificado de 6 mm. en el segmento apical del lóbulo superior derecho (imagen 99). No se observa derrame pleural. No se observan linfonodos mediastínicos mayores de 10 mm. Cambios degenerativos de la columna dorsal.

IMPRESIÓN DIAGNÓSTICA:
Tromboembolía pulmonar sin signos de sobrecarga ventricular. Opacidades reticulares basales derechas, de aspecto inespecífico. Correlacionar con antecedentes clínicos. Ateromatosis aórtica.